TC DE TÓRAX
HALLAZGOS: Árbol traqueo- bronquial principal permeable. No se observan focos de condensación, ni nódulos mayores de 4 mm Superficies pleurales y pericárdicas sin alteraciones. Corazón de tamaño normal. Grandes vasos mediastínicos de calibre y trayecto normales. No se observan linfonodos mediastínicos mayores de 10 mm de diámetro menor. No se observan lesiones traumáticas ni destructivas. Elementos metálicos lineales en glenoides izquierda.
IMPRESIÓN: Examen sin signos de diseminación intratorácica.